Tomografía computada de tórax
Hallazgos: Árbol traqueo-bronquial principal permeable. Secreciones traqueales y en el bronquio fuente derecho. Alteración de la arquitectura pulmonar caracterizada por extenso panal asociado a bronquiectasias por tracción, además de focos parcheados de atenuación en vidrio esmerilado, de distribución predominantemente periférica, basal y posterior. No se observan focos de condensación ni nódulos sospechosos, tampoco derrame pleural. Corazón de tamaño normal. No se observa derrame pericárdico. Leve dilatación de la arteria pulmonar, mide 31 mm. Placas ateromatosas calcificadas en aorta. Linfonodos mediastínicos de hasta 12 mm. Esqueleto torácico sin evidencia de lesiones traumáticas ni destructivas. Tiroides aumentada de tamaño. Pequeña hernia hiatal por deslizamiento.
Impresión: Enfermedad pulmonar difusa fibrosante, con patrón concordante con neumonía intersticial usual (UIP). Leve dilatación de la arteria pulmonar. Hernia hiatal. Bocio leve. Ateromatosis aórtica.